INFORME DE TC DE TÓRAX

HALLAZGOS:
Se obtuvo adecuada presentación del territorio de arteria pulmonar con el medio de contraste endovenoso. El tronco de la arteria pulmonar mide 19 mm. No hay defectos de llene evaluando hasta el nivel subsegmentario. En el parénquima pulmonar no hay opacidades sugerentes de infarto. Existe pequeñas condensaciones periféricas en ambos lóbulos inferiores asociadas a mínimo derrame pleural bilateral. Vía aérea central permeable. Aorta torácica de calibre normal. No observo adenopatías mediastínicas ni derrame pericárdico.

IMPRESIÓN:
Pequeñas condensaciones periféricas de los lóbulos inferiores asociadas a mínimo derrame bilateral. No hay evidencias de tromboembolismo actual.